Hallazgos: Vía aérea principal permeable. Neumotórax laminar izquierdo. Tubo pleural izquierdo con extremo distal en la región basal y medial del espacio pleural. Atelectasias bibasales, mayores a izquierda. No se observa nódulos pulmonares sospechosos. Derrame pleural laminar izquierdo. Grandes vasos mediastínicos de calibre conservado, permeables. Corazón de tamaño normal. Linfonodos mediastínicos de tamaño normal. Pequeña hernia diafragmática posterior derecha con contenido adiposo. Esqueleto torácico sin lesiones traumáticas ni destructivas. Mínimo enfisema de partes blandas en hemitórax izquierdo, en relación con sitio de entrada del tubo pleural.
Impresión: Mínimo hidroneumotórax izquierdo. Atelectasia bibasales.